TC de tórax
Hallazgos: Vía aérea principal permeable. Los nódulos pulmonares bilaterales no presentan cambios. Cámaras cardíacas de tamaño normal. Grandes vasos mediastínicos de trayecto y calibre normales. Algunos placas calcificadas en las paredes aórticas y vasos supraaórticos. Bandas densas residuales en el lóbulo inferior y língula.
Impresión diagnóstica: Nódulos pulmonares estables en tamaño.